INFORME DE TC DE TÓRAX

HALLAZGOS:
Árbol traqueo-bronquial principal permeable. Pulmones sin imágenes de condensación ni nódulos sospechosos. Nódulo sólido poligonal subpleural en el lóbulo medio con aspecto de linfonodo intrapulmonar, sin cambios. Pequeñas imágenes de impactación mucosa del lóbulo medio. Superficies pleurales y pericardio sin alteraciones. Corazón de tamaño normal. Grandes vasos mediastínicos de trayecto y calibre normales. No se observan linfonodos mediastínicos ni axilares aumentados de tamaño. Linfonodo hiliar derecho de 9mm, sin cambios. Esqueleto torácico sin lesiones infiltrativas ni traumáticas. Reservorio de quimioterapia en región pectoral derecha con extremo distal del catéter en vena cava superior. Nódulos tiroideos bilaterales de hasta 5 mm.

IMPRESIÓN DIAGNÓSTICA:
Examen sin evidencias de diseminación torácica.